INFORME DE TC DE TÓRAX
HALLAZGOS: Árbol tráqueo-bronquial principal permeable, con adquisición en espiración, lo que limita la evaluación de los segmentos más basales. Opacidad en vidrio esmerilado en ambos campos pulmonares de predominio en los segmentos basales, que impresiona secundario a hipoinsuflación. No se observa nódulos de aspecto sospechoso. Imagen quística ubicada en el lóbulo medio, aislada, de 6mm. Corazón de tamaño normal. Ateromatosis cálcica de arterias coronarias. No se observa derrame pleural. Pericardio sin alteraciones. Grandes vasos mediastínicos de trayecto y calibre normales. Ateromatosis cálcica de aorta y tronco supraaórtico. No se observan linfonodos mediastínicos aumentados de tamaño. Esqueleto torácico sin lesiones traumáticas ni infiltrativas evidentes.
IMPRESIÓN: Estudio sin evidencias de diseminación intratorácica de tumor primario conocido. Ateromatosis cálcica aorto-coronaria.